Descripción de hallazgos: Pulmones adecuadamente insuflados. No se observan imágenes de condensación. Finas bandas de aspecto cicatricial en el segmento medial del lóbulo medio y basal lateral del lóbulo inferior izquierdo. Pequeños nódulos pulmonares sólidos menores de 4 mm de diámetro en ambos lóbulos inferiores, de aspecto inespecífico. En la base derecha se observa placa pleural calcificada de pleural ovalado de 27 x 11 mm y otra de 5 mm. Corazón de tamaño normal. Pericardio sin alteraciones. Grandes vasos mediastínicos de trayecto y calibre conservado. No se observa linfonodos mediastínicos mayores a 10 mm. Esqueleto óseo torácico sin evidencias de lesiones óseas traumáticas ni destructivas.
Impresión diagnóstica: Placa pleural calcificada basal derecha. Lesiones de aspecto cicatricial en lóbulo medio y lóbulo inferior izquierdo.